TC DE TÓRAX

DESCRIPCIÓN DE HALLAZGOS:
Árbol tráqueo bronquial permeable. Engrosamiento bronquial bilateral No hay foco de condensación. Presenta pequeños nódulos sólidos calcificados el mayor mide 2,5 mm y está ubicado en el segmento lateral del lóbulo medio. Llama la atención una disminución difusa de la atenuación y de la vascularización pulmonar, mayor en las bases, que puede ser secundario a atrapamiento aéreo. Superficies pleurales y pericárdicas sin alteraciones. No hay derrame pleural. Grandes vasos mediastínicos son de calibre y trayecto conservado. La aorta ascendente mide 39 mm. La aorta descendente 29 mm. El tronco de la arteria pulmonar mide 31 mm. Se evidencian múltiples placas ateromatosas calcificadas aórticas y arterias coronarias. Calcificación de válvula aórtica. Osteopenia y cambios degenerativos de columna. Quistes hepáticos y renal derecho.

IMPRESIÓN:
Engrosamiento bronquial y hallazgos sugerentes de atrapamiento aéreo. ¿Bronquiolitis constrictiva? Ateromatosis aórtica y coronaria.. Valvulopatía aórtica.